TC DE TÓRAX

DESCRIPCIÓN DE HALLAZGOS:
Árbol traqueo-bronquial principal permeable. Múltiples nódulos pulmonares bilaterales, se comparan algunos de ellos: Nódulos del lóbulo superior derecho (imágenes 33, 35) miden 18 y 13 mm, no han variado. Nódulo de lóbulo medio (imágen 76) mide 11 mm, sin cambios. Nódulo del lóbulo inferior derecho (imagen 84) mide 22 mm, antes medía 27 mm. Nódulos del lóbulo inferior izquierdo (imágenes 76, 102, 120, 121) miden 18, 17, 10 y 14 mm, antes median 20, 18, 10 y 14 mm respectivamente. Superficies pleurales y pericardio sin alteraciones. Corazón de tamaño normal. Calcificaciones de arterias coronarias. Grandes vasos mediastínicos de calibre normal. Arota elongada con calcificaciones en su pared y placas de ateroma de superficie irregular en arco y aorta descendente. Reservorio de quimioterapia derecho con extremo distal del catéter en la vena cava superior. No se observan linfonodos mediastínicos aumentados de tamaño. Esqueleto torácico sin lesiones óseas destructivas. Discreta elevación del hemidiafragma derecho.

IMPRESIÓN DIAGNÓSTICA:
Enfermedad neoplásica diseminada con múltiples nódulos pulmonares que en su mayoría han permanecido estables. Aorta elongada. Ateromatosis aorto-coronaria.